DESCRIPCIÓN DE HALLAZGOS: Arbol tráqueo bronquial principal permeable. No se observan imágenes de condensación. Bandas atelectásicas en língula. Pequeños nódulos pulmonares, parcialmente calcificados de 2 mm. en el segmento posterior del lóbulo superior derecho y en el segmento lingular superior. Grandes vasos mediastínicos de calibre normal. La aorta ascendente mide 33 mm. y el tronco de la arteria pulmonar 26 mm. No se observa linfonodos mediastínicos aumentados de tamaño. Corazón de tamaño normal.
IMPRESIÓN: Examen sin hallazgos significativos.